Descripción de hallazgos:
Tráquea y bronquios principales permeables. No se observa foco de condensación. Nódulo sólido en el segmento basal del LII de 7 mm (imagen 267) y otros nodulillos de 3 mm en el bilaterales, sin cambios. Nódulos calcificados del LID, sin cambios. Muy tenues infiltrados reticulares y el vidrio esmerilado bibasales. Se mantienen las bronquiloectasias por tracción mediales basales. Discreto enfisema pulmonar paraseptal. Superficies pleurales y pericárdicas conservadas. Grandes vasos mediastínicos de calibre y trayecto normal. Corazón levemente aumentado de tamaño. No se observa linfonodos aumentados de tamaño. Cambios quirúrgicos de esófago - entero anastomosis. No se observa lesiones óseas infiltrativas ni traumáticas. Cambios degenerativos en columna dorsal.

Impresión:
Control de nódulos pulmonares, estables. Resto sin cambios.